Informe de TC de tórax
Hallazgos: Se observa imagen de hematoma intramural con un espesor maximo de 1 cm. que compromete solo la aorta descendente distal al origen de la arterai subclavia izquierda y El lumen de la aorta alcanza un diámetro de aproximadamente 2,4 cm. En la mitad inferior de la aorta descendente se observa un pseudo aneurisma con una comunicación con el lumen verdadero de aproximadamente 4,8 cm de longitud. En la aorta descendente proximal, por su borde externo, se observa una pequeña úlcera penetrante. La aorta ascendente no presenta alteraciones, salvo la presencia de abundantes placas ateromatosas calcificadas. También se observa abundantes placas calcificadas en las paredes de la aorta descendente. Stent en arteria subclavia izquierda. No se observa derrame pericárdico. Derrame pleural laminar bilateral con densidad en rango de líquido, con atelectasia pasiva en el parénquima pulmonar adyacente . Calcificaciones del anillo de la válvula mitral.
Impresión diagnóstica: Imagen de hematoma intramural comprometiendo la aorta descendente con imagen de pseudo aneurisma en su mitad inferior. Pequeña ulcera penetrante en aorta descendente proximal.